Hallazgos: Árbol tráqueo-bronquial principal permeable. Leve engrosamiento de las paredes bronquiales. Grandes vasos mediastínicos de trayecto y calibre normal. Pulmones bien insuflados, sin imágenes de condensación. Opacidades nodulares pequeñas en los lóbulos superiores, en mayor número a derecha, algunos de ellos con densidad en vidrio esmerilado. Nódulos pleurales bilaterales No se observa derrame pleural. No se observa linfonodos mediastínicos aumentados de tamaño. Corazón de tamaño normal. Algunas placas parietales calcificadas aórticas. Nódulo tiroideo izquierdo de 16 mm, hipodenso.
Impresión diagnóstica: Pequeñas opacidades nodulares en los lóbulos superiores que posiblemente corresponden a leves cambios inflamatorios o signos de bronquiolitis respiratoria.